Informe de TC de tórax

Hallazgos:
Tráquea y bronquios principales permeables, de calibre normal. En ambos ápices pulmonares se observa cambios fibróticos con patrón reticular y bronquiectasias por tracción, sin cambios. No se observan focos de condensación, nódulos, derrame pleural ni neumotórax. Adenopatía axilar derecha con centro hipodenso, que mide 9 mm. Linfonodo de 4 mm en la cadena mamaria interna izquierda, sin cambios. No se observan adenopatías mediastínicas mayores de 10 mm. Corazón de tamaño normal. Sin derrame pericárdico. Grandes vasos mediastínicos de calibre y trayecto normal. Linfonodo en la región pectoral izquierda a nivel de la sexta costilla, de mayor tamaño, ahora mide 5 mm. Esqueleto torácico sin lesiones infiltrativas ni traumáticas evidentes. Discopatía degenerativa de columna dorsal.

Impresión:
Adenopatía axilar derecha.